Tomografía computada de tórax

Hallazgos:
Tráquea y vía aérea central permeables. Extensas adenopatías infiltrativas que ocupa la región cervical inferior especialmente izquierda, supraclavicular izquierda, en todos los compartimentos del mediastino, y en ambos hilios pulmonares mayor a derecha donde determinan oclusión de bronquios segmentarios basales. Como diámetro aproximado de esta masa infiltrativa, el componente supraclavicular izquierdo mide 30 mm, en la región supra aórtica 25 mm, para traqueal derecha 28 mm, subcarinal 28 mm, y en hilio pulmonar derecho 25 mm. La vena cava superior se ve desplazada y disminuida de calibre en relación a la masa paratraqueal, sin embargo es permeable. Vía aérea central permeable, pulmones adecuadamente insuflados, engrosamiento de los septos interlobulillares en el lóbulo inferior derecho. Pequeños focos de condensación en torno a la masa de adenopatías del hilio derecho, que pudiera presentar hemorragia parenquimatosa. No se observa derrame pleural. Derrame pericárdico laminar. Cambios postquirúrgicos de mastectomía derecha. No se demostró lesiones óseas destructivas.

Impresión diagnóstica:
Extensa diseminación neoplásica en forma de masa infiltrativa de adenopatías confluentes cervicales inferiores, y mediastínicas con extensión a los hilios pulmonares. Opacidades pulmonares parenquimatosas en lóbulo inferior derecho, que puede representar hemorragia perilesional de la masa hiliar descrita.